TOMOGRAFÍA COMPUTADA DE TÓRAX
HALLAZGOS: Se logra adecuado contraste a nivel de arteria pulmonar y ramas segmentarias. No se observan defectos de llene sugerentes de trombos. Arteria pulmonar a nivel de la bifurcación de calibre normal. Dilatación de la venas ácigo y hemiácigos, sin lograr observar en este estudio a la vena cava inferior. Cámaras cardiacas de tamaño normal, sin desviación de septo y con relación VD/VI menor a 1. Árbol tráqueo-bronquial principal permeable. Grandes vasos mediastínicos de trayecto y calibre normal. Pulmones relativamente bien insuflados, sin imágenes de condensación. Se observa un patrón de atenuación en vidrio esmerilado, parcheado, bilateral. No se identifica dilatación bronquial. No se observa derrame pleural. No se observa linfonodos mediastínicos aumentados de tamaño.
IMPRESIÓN: Examen negativo para tromboembolismo pulmonar. Patrón de atenuación en vidrio esmerilado bilateral, de carácter inespecífico. Dilatación de las venas ácigos y hemiácigos que podría ser secundario a una variante correspondiente a interrupción de la vena cava inferior.